Hallazgos:
Tráquea y bronquios principales permeables. Leve engrosamiento bronquial difuso. No se identifican imágenes de condensación. Opacidad nodular de 4 mm en el segmento superior del lóbulo inferior derecho (imagen 191). Mínimo enfisema centrolobulillar. Superficies pleurales y pericardio sin alteraciones. Grandes vasos mediastínicos de calibre y trayecto normales. Corazón de tamaño normal. No se identifican linfonodos mediastínicos ni axilares mayores de 10 mm. Esqueleto torácico sin lesiones de aspecto destructivo ni infiltrativo evidentes. Aparente ascenso del fondo gástrico al mediastino posterior y con engrosamiento parietal asociado.

Impresión:
Pequeño nódulo pulmonar derecho, de naturaleza indeterminada. Mínimo enfisema pulmonar. Hernia hiatal, con aparente engrosamiento parietal. Se sugiere estudiar en forma dirigida.